Informe de TC de tórax
Hallazgos: No han aparecido focos de condensación ni nódulos sospechosos. Bandas atelectásicas bibasales. No se observa derrame pleural ni neumotórax. Corazón y vasos del mediastino sin cambios. Pequeño nódulo hipodenso tiroideo izquierdo. Resto del estudio sin variaciones significativas que consignar.